TOMOGRAFÍA COMPUTADA DE TÓRAX
ANTECEDENTES CLÍNICOS: Tromboembolismo pulmonar, EPD tipo UIP, hipertensión pulmonar severa. Se compara con examen del 30 de octubre de 2017.
DESCRIPCIÓN DE HALLAZGOS: Adecuado contraste de la arteria pulmonar y sus ramas principales. No se observa defectos de llene sugerentes de trombos. Tronco arterial pulmonar de calibre normal. Corazón de tamaño conservado. No se observa derrame pericárdico. Calcificaciones coronarias. Extensas calcificaciones parietales aórticas y en el origen de los troncos supraaórticos. Linfonodos mediastínicos levemente aumentados de tamaño, menores que en examen previo. No se observa derrame pleural. Vía aérea principal permeable. Signos de enfermedad pulmonar intersticial con panalización en los lóbulos inferiores, mayor a derecha. Los focos de condensación bilaterales han disminuido significativamente, persistiendo sólo vidrio esmerilado perihiliar derecho y en los lóbulos inferiores. No se observan lesiones óseas infiltrativas. Nódulos tiroideos bilaterales.
IMPRESIÓN: Sin evidencias de tromboembolismo pulmonar. Significativa disminución de los focos neumónicos bilaterales. Disminución de tamaño de las adenopatías mediastínicas. Resto sin cambios significativos.